Hallazgos. Tráquea y bronquios principales permeables y de calibre normal. Pulmones bien expandidos. Múltiples opacidades en vidrio esmerilado de predominio periférico, que comprometen difusamente ambos campos pulmonares. Imágenes lineales de aspecto reticular en ambas bases pulmonares. Corazón de tamaño normal. No se identifica derrame pleural ni pericárdico. Ateromatosis aórtica. Arteria pulmonar de calibre normal. No hay imagen de embolias.

Impresión diagnóstica:
Hallazgos altamente sugerentes de neumonía COVID 19 - Patrón típico. No hay imágenes de embolia pulmonar.